Tomografía computada de tórax
Descripción de hallazgos: Se observan defectos de llene en ramas de la arteria pulmonar para los segmentos basal medial, basal posterior y lateral del lóbulo inferior derecho compatibles con trombos. Tronco de la arteria pulmonar de 24 mm de diámetro. Cámaras cardiacas de tamaño conservado, con relación VD/VI < 1. Grandes vasos mediastínicos de calibre normal. Placas ateromatosas calcificadas aórticas y en troncos supraaórticos. Reservorio en zona pectoral derecha con en extremo del catéter en la vena cava superior. No se observan linfonodos mediastínicos aumentados de tamaño. Pericardio sin alteraciones. Árbol traqueo-bronquial principal permeable. Opacidad en vidrio esmerilado, de base pleural, en la lingula y en el lóbulo inferior izquierdo. Atelectasias subsegmentarias bibasales. Se observan nódulos bilaterales, el mayor de 5mm en el segmento lateral del lóbulo medio (imagen 208). Esqueleto torácico sin lesiones traumáticas ni infiltrativas evidentes. Hernias de Bochdaleck bilaterales con contenido adiposo. Cambios postquirúrgicos de gastrectomía total con esófago-yeyuno-anastomosis. Lesión focal renal derecha que puede corresponder a carcinoma de células renales, sin cambios significativosen comparación al estudio previo. Hidronefrosis ipsilateral sin cambios significativos. Nódulo tiroideo derecho hipodenso de 7mm que se sugiere estudiar con ecografía.
Impresión: Signos de tromboembolismo pulmonar agudo en ramas de la arteria pulmonar del lóbulo inferior derecho, sin signos de sobrecarga ventricular derecha. Focos de condensación en el lóbulo inferior izquierdo y en la língula, de base pleural. Nódulos pulmonares de aspecto indeterminado que se sugiere controlar. Atelectasias subsegmentarias bibasales. Lesión focal renal derecha que puede corresponder a carcinoma de células renales, sin cambios con respecto a estudio previo.